HALLAZGOS: Tráquea y bronquios principales permeables. Disminución en densidad y extensión de los focos pulmonares visibles en examen previo. En el segmento apicoposterior del LSI han aparecido areas de atenuación en vidrio esmerilado parchadas. No se observa elementos sugerentes de fibrosis. Quiste pulmonar aislado de 12 mm del segmento anterior del LSD, sin cambios. Bandas parenquimatosa de aspecto atelectásico del LII. No han aparecido focos de condensación ni nódulos pulmonares sospechosos. Superficies pleurales sin alteraciones. Corazón de tamaño normal. Calcificaciones coronarias y de los planos valvulares aórtico y mitral. Pericardio fino. Grandes vasos mediastínicos de trayecto y calibre normal. Ateromatosis aórtica. Dilatación esofágica. No se observan linfonodos aumentado de tamaño. Esqueleto tóracico sin lesiones traumáticas ni destructivas.
IMPRESIÓN: Remisión parcial de los focos pulmonares descritos en examen previo. Aparición de nuevos focos de atenuación en vidrio esmerilado en el LSI. Ateromatosis aortocoronaria. Dilatación esofágica.